TC de tórax

Descripción de hallazgos:
Tráquea y bronquios permeables. Enfisema pulmonar de predominio paraseptal mayor en los lóbulos superiores. Signos de progresión de la enfermedad intersticial caracterizado por opacidades lineales e interfases irregulares de predominio cortical, periférico, mayor en la regiones basales. Aumento atenuación en vidrio esmerilado periférico, en estas misma zonas. Se ha desarrollado panalización en la regiones basales y mayores bronquiectasias por tracción, particularmente en el lado derecho. No se observan focos de condensación. El nódulo pulmonar del LID no presenta cambios significativos. No se observan nódulos sospechosos. Atrapamiento aéreo en el LM. Pequeños nódulos bilaterales de 1- 2 mm y pequeñas calcificaciones parenquimatosas bilaterales asociadas a la enfermedad intersticial descrita. Aumento de calibre del tronco de la arteria pulmonar, mide 32 mm. Placas de calcio a la pared aórtica. Corazón de tamaño normal. No se observan linfonodos mediastínicos o hiliares aumentados de tamaño. No se identifican lesiones óseas destructivas. Pequeño nódulo suprarrenal izquierdo sin cambios.

Impresión:
Signo de progresión de la enfermedad intersticial y de los elementos de fibrosis al comparar con estudio anterior. En el diagnóstico diferencial cabe mencionar una NSIP, Síndrome mixto de enfisema y fibrosis, y neumonitis por hipersensibilidad crónica. Enfisema pulmonar. Aumento de calibre del tronco de la arteria pulmonar sospechoso de hipertensión pulmonar. Nódulo pulmonar derecho estable.